Tomografía computada de tórax

Hallazgos:
Vía aérea principal permeable. No se observa imágenes de condensación. No se observa derrame pleural ni neumotórax. Grandes vasos mediastínicos de trayecto y calibre normales. Corazón de tamaño normal. Algunos linfonodos supraclaviculares derechos y mediastínicos de hasta 10 mm. Pequeñas hernias diafragmáticas posteriores bilaterales con contenido adiposo.

Impresión:
Examen sin hallazgos significativos. /addendum 3-Jan-14 Addendum creado por [NOMBRE] Addendum: Adenopatía axilar derecha de 22 mm.